HALLAZGOS: Árbol tráqueo-bronquial principal permeable. Grandes vasos mediastínicos de trayecto y calibre normal. Pulmones bien insuflados, sin sombras de condensación. Nódulo cavitado y de bordes discretamente espiculados de 17mm x 10mm en segmento apicoposterior del lóbulo superior izquierdo. Nódulo subpleural de 3mm en segmento apical de lóbulo superior derecho y nódulo de 2mm en segmento superior de lóbulo inferior derecho. No se observa derrame pleural. No se observan linfonodos hiliares ni mediastínicos aumentados de tamaño. Corazón de tamaño normal.
IMPRESIÓN DIAGNÓSTICA: Nódulo sospechoso en lóbulo superior izquierdo. Pequeños nódulos de naturaleza indeterminada en pulmon derecho.